Hallazgos: Se obtiene adecuado contraste de la arteria pulmonar y sus ramas principales, la cual presenta un diámetro de 28 mm. Se observan defectos de llene a nivel de los segmentos posterior y medial del lóbulo inferior derecho, y del segmento superior del mismo lóbulo. Corazón de tamaño conservado. En especial la relación ventrículo derecho-izquierdo es adecuada. Aorta de trayecto y calibre habitual. Árbol traqueobronquial principal permeable. Linfonodos paratraqueales bilaterales menores a 10 mm. Fenómeno hipoventilatorio en ambas bases pulmonares, en su aspecto posterior, y mínimo derrame pleural bilateral. Nódulo tiroideo izquierdo hipodenso de 7 mm.
Impresión: Tromboembolismo pulmonar agudo a nivel segmentario del lóbulo inferior derecho, sin signos de sobrecarga del ventrículo derecho. Leve derrame pleural bilateral. Pequeño nódulo tiroideo izquierdo.